TC de tórax
Hallazgos: Tumor renal izquierdo operado. Se compara con tomografía de febrero de 1018. Hallazgos. Vía aérea principal permeable. No se observa focos de condensación ni nódulos pulmonares sospechosos. Nódulos calcificados en el lóbulo superior derecho y lóbulo inferior izquierdo, benignos. Atelectasias en banda en lóbulo medio y língula. No se observa derrame pleural. Grandes vasos mediastínicos permeables y de calibre normal. Placa de ateroma parcialmente calcificada en el arco aórtico. Corazón de tamaño normal. No se observa derrame pericárdico. Pequeña hernia hiatal por deslizamiento. Sin lesiones óseas de carácter agresivo. No se observa adenopatías.
Impresión diagnóstica: Sin evidencia de diseminación secundaria.